Informe de TC de tórax

Hallazgos:
Examen técnicamente adecuado, con buena opacificación de la arteria pulmonar y sus ramas. No se observan defectos de llene en el árbol arterial pulmonar compatibles con trombos. Tronco de la arteria pulmonar de 22 mm de diámetro. Cámaras cardiacas de tamaño conservado, con relación VD/VI < 1. Grandes vasos mediastínicos sin alteraciones. No se observan linfonodos mediastínicos aumentados de tamaño. Superficies pleurales y pericardio sin alteraciones. Árbol traqueo-bronquial principal permeable. No se observan imágenes de condensación ni nódulos sospechosos. Leve cantidad de retículo subpleural en porción declive de ambos lóbulos inferiores. Esqueleto torácico sin lesiones traumáticas ni infiltrativas. Discretos cambios degenerativos de la columna dorsal. En el domo hepático se identifica una lesión hipodensa, de aspecto quístico, que mide 74 x 68 mm en el plano axial.

Impresión:
Examen sin evidencias de tromboembolismo pulmonar. Lesión focal hepática, de aspecto quístico.